Hallazgos:
Árbol traqueo-bronquial principal permeable. Pulmones adecuadamente insuflados, sin imágenes de condensación. Persisten algunos nódulos pulmonares bilaterales menores de 4mm, sin cambios significativos respecto a estudio anterior. Se ha mantenido la pequeña imagen quística de 10 mm en el segmento anterior del LSI, sin cambios. Superficies pleurales y pericardio sin alteraciones. Corazón de tamaño normal. Grandes vasos mediastínicos de trayecto y calibre normales. El tronco de la arteria pulmonar mide 20 mm. No se observan linfonodos mediastínicos aumentados de tamaño. Reservorio de quimioterapia en región pectoral izquierda, con extremo de catéter en tronco venoso innominado. Esqueleto torácico sin lesiones de aspecto agresivo.

Impresión:
Examen sin cambios significativos respecto a estudio anterior. Pequeños nódulos pulmonares, sin cambios.